TC de tórax
Descripción de hallazgos: Vía aérea principal permeable. Ascenso diafragmático derecho. No se observa focos de condensación. Atelectasia de gran parte del lóbulo inferior derecho y atelectasias subsegmentarias en lóbulo medio, língula y lóbulo inferior izquierdo. Nódulo pulmonar subpleural con calcificaciones gruesas de aproximadamente 9 mm en el lóbulo medio (imagen 58 ventana pulmonar). Pequeño nódulo completamente calcificado de 2 mm en el segmento apicoposterior de lóbulo superior izquierdo, benigno. Leve derrame pleural bilateral, mayor a derecha. Grandes vasos mediastínicos permeables y de calibre conservado. Calcificaciones parietales aórticas. Corazón de tamaño normal. Calcificaciones coronarias. No se observa derrame pericárdico. Linfonodos mediastínicos de tamaño normal. Tiroides pequeña, heterogénea. Esqueleto torácico sin lesiones destructivas.
Impresión diagnóstica: Leve derrame pleural bilateral. Atelectasia del lóbulo inferior derecho. Nódulo parcialmente calcificado en el lóbulo medio, de aspecto no agresivo, pudiera corresponder a hamartoma. Ateromatosis aortocoronaria.